Tomografía computada de tórax
Hallazgos: Examen técnicamente adecuado, con buena opacificación de arteria pulmonar y sus ramas. No se observa defectos de llene en árbol pulmonar, compatible con trombos. Tronco de la arteria pulmonar de calibre normal, mide 26 mm. Corazón de tamaño conservado, con relación VD - VI menor a 1. Leve derrame pericárdico. Restantes vasos mediastínicos de calibre conservado. Ateromatosis de arterias coronaria, vasos supraaórticos y aorta, identificando en el cayado aórtico placas parcialmente calcificadas, irregulares, algunas con imágenes de ulceración. Marcapasos ubicado en región pectoral izquierda, con electrodos en aurícula derecha y ventrículo derecho. Derrame pleural bilateral, de moderada cuantía a derecha, asociado a atelectasia del lóbulo inferior derecho y de leve cuantía a izquierda. Linfonodos mediastínicos de hasta 10 mm, algunos parcialmente calcificados. Árbol traqueo bronquial principal permeable, con algunas secreciones en extremo distal de la tráquea. Engrosamiento del intersticio axial, asociado a septos engrosados, opacidades en vidrio esmerilado peribronquiales centrales y pequeñas opacidades centro- lobulillares bilaterales, de predominio en lobulos superiores. Esqueleto dorsal sin lesiones traumáticas ni infiltrativas evidentes. Cambios degenerativos discoosteofítico multisegmentario de la columna dorsal. Enfisema de las partes blandas torácico anterior izquierdo. Segmentos visibles de colon sobredistendidos, hasta 8 cm en colon transverso. Vesícula sobredistendida, mide 11 cm, no asociada a aumento de la atenuación del tejido adiposo adyacente.
Impresión diagnóstica: Examen sin signos de tromboembolismo pulmonar. Derrame pleural bilateral, de moderada cuantía a derecha asociado a atelectasia bibasal. Edema pulmonar. Leve derrame pericárdico. Ateromatosis aórtica y coronaria.